TC de tórax
Descripción de hallazgos: Árbol traqueo-bronquial principal permeable. Pulmones adecuadamente insuflados, sin imágenes de condensación. Opacidades en vidrio esmerilado de distribución predominantemente subpleural que comprometen todos los lóbulos pulmonares, que tienden a ser más difusa en lóbulos inferiores, que impresionan de mayor densidad y leve mayor extensión respecto a estudio previo. Ha aparecido tenue retículo subpleural asociado. No se observa panalización ni bronquiolectasias por tracción. Pequeñas opacidades nodulares en vidrio esmerilado, menores de 6 mm, en segmento apical del lóbulo superior derecho (imágenes 110 y 126) y en segmento apicoposterior de LSI (imagen 120), sin cambios. No se observa nódulos sólidos sospechosos. Superficies pleurales y pericardio sin alteraciones. Corazón de tamaño normal. El tronco de la arteria pulmonar mide 26 mm. Grandes vasos mediastínicos de trayecto y calibre normales. No se observa adenopatías mediastínicas. Pequeña hernia hiatal por deslizamiento. Esófago torácico a proximal de calibre conservado. Esteatosis hepática difusa, con granuloma calcificado de 12 mm en segmento VIII. Algunas calcificaciones perihepáticas posteriores menores de 3 mm de aspecto residual, sin cambios. Nódulo suprarrenal izquierdo de 13 mm y 15 UH, estable. No se observa lesiones óseas de aspecto agresivo. Cambios degenerativos en columna dorsal.
Impresión: Leve progresión de la EPID en relación a su enfermedad de base, probablemente NSIP. Pequeñas opacidades nodulares en vidrio esmerilado en lóbulos superiores, sin cambios. Pequeña hernia hiatal. Esteatosis hepática difusa. Nódulo suprarrenal izquierdo estable.